INFORME DE TC DE TÓRAX

DESCRIPCIÓN DE HALLAZGOS:
El foco de condensación del segmento superior del lóbulo inferior derecho ha disminuido discretamente de tamaño, persistiendo la imagen de excavación central. En este segmento, sin embargo ha aparecido otro pequeño foco de condensación periférico. También se observa importante aumento de las densidades centrolobulillares en el lóbulo superior izquierdo, incluyendo la língula, con algunas imágenes en árbol en brote y otros focos de condensación lobulillares. Ha aparecido un área de opacidad en vidrio esmerilado en el segmento ápico posterior de este lóbulo. Se observa además un discreto aumento de las densidades centrolobulillares en el lóbulo inferior izquierdo. El árbol traqueo bronquial principal se observa permeable. Persiste el engrosamiento difuso de las paredes bronquiales. Persiste el derrame pleural derecho con realce de las hojas pleurales. Ganglios mediastínicos e hiliares bilaterales calcificados. Micronódulos pulmonares de distribución perilinfática, en los lóbulos superiores, sin cambios. Las estructuras vasculares mediastínicas no presentan alteraciones, salvo algunas placas calcificadas ateromatosas. Corazón de tamaño normal. Derrame pericárdico laminar.

IMPRESIÓN DIAGNÓSTICA:
Las imágenes descritas sugieren progresión del proceso inflamatorio - infeccioso pulmonar. Se sugiere considerar la posibilidad de TBC. El patrón micronodular de distribución perilinfática es compatible con neumoconiosis o sarcoidosis.